TC de tórax
ANTECEDENTES CLINICOS: Fumadora. HALLZGOS: Árbol traqueo bronquial principal permeable. Parénquima pulmonar de estructura normal sin focos de condensación. Nódulo de 5 mm, bien delimitado, en segmento lateral de LM. Superficies pleurales y pericardio sin alteraciones. Grandes vasos mediastínicos sin alteraciones. Calcificaciones parietales aórticas y coronarias. Corazón de tamaño normal. Linfonodos mediastínicos de tamaño normal. Esqueleto torácico sin alteraciones. Clips metálicos abdominales.
Impresión: Nodulo pulmonar de lobulo medio.